TC de tórax
Hallazgos: Arbol tráqueo bronquial principal permeable. No se observan focos de condensación. La imagen nodular en vidrio esmerilado del segmento inferior de la língula se observa de similares características que en estudio anterior. No han aparecido nuevas lesiones nodulares. Superficies pleurales y pericardio sin alteraciones. Corazón y grandes vasos sin cambios. No se observa linfonodos mediastínicos aumentados de tamaño. Calcificaciones en mama derecha y esclerosis parcial de algunos cuerpos vertebrales sin variaciones.
Impresión: Opacidad nodular en la língula estable.